TC de tórax
Hallazgos: Examen técnicamente adecuado, con buena opacificación de la arteria pulmonar y sus ramas. No se observan defectos de llene en el árbol arterial pulmonar compatibles con trombos. Tronco de la arteria pulmonar de 25 mm de diámetro. Cámaras cardiacas de tamaño conservado, con relación VD/VI < 1. Grandes vasos mediastínicos sin alteraciones. No se observan linfonodos mediastínicos aumentados de tamaño. Moderado derrame pleural bilateral, asociado a atelectasias que compromenten casi complemtamente ambos lóbulos inferiores. Árbol traqueo-bronquial con tubo traqueal bien situado, a 30 mm de la carina. Esqueleto torácico sin lesiones traumàticas. Catéteres venosos epicutáneo y supraclavicular izquierdo, y yugular derecho sin cambios de posición. Sonda enteral con extremo distal en fondo gástrico.
Impresión: Examen sin evidencias de tromboembolismo pulmonar. Moderado derrame pleural bilateral, asociado a atelectasias pasivas bibasales.